Tomografía computada de tórax

Hallazgos:
Vía aérea principal permeable, de calibre conservado. No se observa focos de condensación. Nódulos de 4 mm en el segmento apical del lóbulo superior derecho (imágenes 65 y 73). No se observa nódulos pulmonares de morfología sospechosa. Pequeñas impactaciones mucosas de la vía aérea distal en língula y lóbulo medio. No se observa derrame pleural. Superficie pleural lisa. Grandes vasos mediastínicos permeables y de calibre normal. Placas de ateroma parcialmente calcificadas aórticas. Corazón de tamaño normal. No se observa derrame pericárdico. No se observa adenopatías mediastínicas ni hiliares. Pequeños nódulos hipodensos tiroideos izquierdos. Esqueleto torácico sin lesiones destructivas.

Impresión diagnóstica:
Ateromatosis aórtica. Pequeños nódulos tiroideos